Informe de TC de tórax
Hallazgos: Vía aérea principal permeable, con leve engrosamiento bronquial difuso y escasas secreciones traqueales. Retículo intralobulillar asociado a leve vidrio esmerilado, bronquiectasias y bronquiolectasias por tracción de predominio periférico y en lóbulos inferiores. No se observa panalización. Persisten sin cambios algunos pequeños focos de fibrosis peribroncovascular más evidente hacia las bases. Áreas de atrapamiento aéreo, más evidentes en este control. No se identifican focos de condensación ni nódulos sospechosos. Pequeños nódulos subpleurales calcificados, benignos y sin cambios. Pericardio sin alteraciones. No se aprecia derrame pleural. Grandes vasos mediastínicos de calibre conservado. Calcificaciones en arterias coronarias aorta y arteria subclavia izquierda.. Corazón de tamaño normal. Pequeñas adenopatía hiliar derecha de hasta 10 mm y otra subcarinal de 18 mm. No se identifican lesiones óseas destructivas en el esqueleto torácico. Hernia hiatal por deslizamiento. Lesión hipodenso exofítico renal derecha de aspecto quístico.
Impresión: Enfermedad pulmonar difusa con elementos de fibrosis y bronquiolitis constrictiva, que no han variado significativamente. Pudiera estar relacionado con enfermedad de base (AR). Hernia hiatal. Ateromatosis aórtica, coronaria y de vasos supraaórticos. Adenopatías hiliar derecha y subcarinal.